INFORME DE TC DE TÓRAX

HALLAZGOS:
Insuflación pulmonar adecuada. Pequeños nódulos pulmonares calcificados de aspecto residual. Tres nódulos no mayores de 2 a 3mm de diámetro en el lóbulo superior derecho sin evidencias de calcificaciones. Árbol traqueo bronquial principal permeable. Estructuras vasculares mediastínicas sin alteraciones, salvo algunas calcificaciones en las paredes aórticas. No se observa linfonodos mediastínicos aumentados de tamaño. Cámaras cardíacas de tamaño normal. No se observa derrame pericárdico.

IMPRESIÓN DIAGNÓSTICA:
Nódulos pulmonares calcificados de aspecto benigno. Pequeños nódulos subcentimétricos de naturaleza indeterminada en el lóbulo superior derecho. Ateromatosis cálcica aórtica.